Informe de TC de tórax
Hallazgos: Árbol tráqueo bronquial principal permeable. Pulmones sin imágenes de condensación ni nódulos sospechosos. Atelectasias subsegmentarias basales izquierdas. Líquido laminar pleural izquierdo. Pericardio sin alteraciones. Corazón de tamaño normal. Pequeña placa ateromatosa calcificada en el arco aórtico. Grandes vasos mediastínicos de calibre normal. Adenopatías cervicales inferiores, mediastínicas prevasculares, subaórticas, paratraqueales inferiores derechas, subcarinales, paracardíacas, axilares, supraclaviculares e hiliares bilaterales de hasta 18 mm a nivel cervical inferior izquierdo. Pequeñas adenopatías submaxilares bilaterales. Fractura antigua del segundo arco costal anterior derecho. No se observa lesiones óseas infiltrativas. Lesión focal en el lóbulo tiroídeo izquierdo, sólido-quística con calcificaciones.
Impresión: Adenopatías mediastínicas, hiliares, axilares y cervicales inferiores bilaterales. Nódulo tiroídeo izquierdo.